TC de tórax

Descripción de hallazgos:
Árbol tráqueo-bronquial principal permeable. No se observan imágenes de condensación. Pequeños nódulos de 2mm en segmento anterior del LSD (imagen 142) y otro en el segmento basal lateral del LID (imagen 223), inespecíficos. Nódulo de 5mm adosado a la cisura en segmento posterior del LSD (imagen 120) con el aspecto de un linfonodo intrapulmonar. Grandes vasos mediastínicos de trayecto y calibre conservados. Placas ateromatosas calcificadas en arco aórtico. Pericardio sin alteraciones, No se observa derrame pleural. Corazón de tamaño normal. Calcificaciones en vasos coronarios. No se observa linfonodos mediastínicos mayores de 10mm. Linfonodos subcarinal e hiliar izquierdo parcialmente calcificado. Disminución difusa de la densidad ósea.

Impresión diagnóstica:
Ateromatosis aortocoronaria.